Tomografía computada de tórax
Hallazgos: Vía aérea principal permeable. Atelectasia parcial de los lóbulos inferiores. Enfisema centrolobulillar leve. Derrame pleural bilateral leve, con densidad de agua. Grandes vasos mediastínicos permeables. Corazón de tamaño normal. Linfonodos mediastínicos de tamaño conservado. Catéter yugular derecho con extremo distal en vena cava superior. Tiroides heterogénea. Esqueleto torácico sin lesiones destructivas.
Impresión diagnóstica: Leve derrame pleural bilateral. Atelectasias bibasales. Enfisema pulmonar.